Tomografía computada de tórax

Hallazgos:
Árbol traqueo-bronquial principal permeable, con algunas secreciones mucosas aisladas. No se observan focos de condensación. Nódulos sólidos pulmonares de hasta 3 mm, a modo ejemplo en el segmento apical de lóbulo superior derecho (imagen 62), segmento anterior del lóbulo superior derecho (imagen 117), en língula (imágenes 147, 186 y 204) y en el lóbulo medio (Imagen 165). Superficies pleurales y pericardio sin alteraciones. Corazón de tamaño normal. Grandes vasos mediastínicos de trayecto y calibre normales. No se observan linfonodos mediastínicos aumentados de tamaño. Esqueleto torácico sin lesiones destructivas evidentes.

Impresión:
Pequeños nódulos pulmonares, indeterminados.